TOMOGRAFÍA COMPUTADA DE TÓRAX

DESCRIPCIÓN DE HALLAZGOS:
Tubo endotraqueal adecuadamente posicionado. Sonda enteral avanzada a estómago. Línea venosa yugular derecha con su extremo distal en vena cava superior. Dos drenajes pleurales derechos, uno en situación paramediastínica anterior donde ya no se observa derrame significativo. El segundo tubo de drenaje paramediastínico apical posterior presenta escaso contenido endoluminal, situándose en relación a escaso derrame y de menor cuantía respecto a control previo. Resolución del derrame pleural izquierdo, actualmente sólo laminar. Aumento de atenuación del tejido adiposo en mediastino, como signos de regresión de la colección mediastínica que se controla. Escasas burbujas de gas en cavidad pleural derecha. Persisten los focos de condensación de ambos lóbulos inferiores sin cambios significativos. No han aparecido nuevos focos. Bandas atelectásicas bibasales. El resto del examen no muestra hallazgos significativos.

IMPRESIÓN:
Regresión de la colección mediastínica anterior. Disminución del derrame pleural bilateral, de leve cuantía a derecha y laminar a izquierda. Los focos de condensación se mantienen de similares características.